Informe de TC de tórax

Descripción de hallazgos:
Artefacto de movimiento respiratorio. Se ha instalado cánula de traqueostomía a 58 mm de la carina. Tráquea y bronquios principales permeables. Discreto engrosamiento de las paredes bronquiales, con leve dilatación de bronquios segmentarios en lóbulos inferiores. No se observa focos categóricos de condensación. Ascenso del hemidiafragma izquierdo con atelectasia parcial del lóbulo inferior izquierdo y derrame pleural laminar ipsilateral. Persiste la imagen nodular de 11 mm en el segmento anterior del lóbulo superior derecho (imagen 156) . Nódulos calcificados benignos sin cambios. No han aparecido nuevos nódulos pulmonares mayores de 4 mm. Enfisema pulmonar de predominio paraseptal. Grandes vasos mediastínicos permeables. Placas ateromatosas hipodensas aórticas que comprometen predominantemente la aorta descendente, con algunas parcialmente calcificadas. Dilatación de hasta 47 mm de la porción supradiafragmática, sin cambios significativos. Leve dilatación de la raíz aórtica, que mide 45 mm. Algunas arterias bronquiales dilatadas desde el arco aórtico distal. Corazón de tamaño normal. No se observa derrame pericárdico. Persiste la adenopatía hiliar derecha de 25 mm. No se observan linfonodos mediastínicos mayores de 10 mm.. Esqueleto torácico sin lesiones infiltrativas evidentes. Sondas cursando por esófago, con extremo distal infradiafragmático. Catéter venoso yugular izquierdo, con extremo distal en vena innominada.

Impresión:
Adenopatía hiliar derecha, sin cambios. Nódulos pulmonares derechos de naturaleza indeterminada, estables. Atelectasia parcial de lóbulo inferior izquierdo. Derrame pleural izquierdo laminar. Aneurisma de aorta descendente, dilatación de raíz aórtica y ateromatosis aórtica, sin variaciones significativas.